TC de tórax

Hallazgos:
Tubo de adecuada representación, de tronco y las ramas de la arteria pulmonar, el tronco de la arteria pulmonar mide 3 cm y hay dilatación de las ramas intra pulmonares. Ocupación parcial del lumen de la rama lobar inferior derecha, y la rama basal lateral se ve dilatada, no observo otros defectos de llene del territorio arterial pulmonar. Dilatación del ventrículo derecho de modo que la relación de diámetro entre ventrículo derecho y ventrículo izquierdo es mayor a 1. Cardiomegalia lobar. No hay derrame pleural ni pericárdico, En el parénquima pulmonar persiste un compromiso difuso caracterizado por focos de aumento de la densidad en vidrio esmerilado, panalización de predominio periférico y basal, y enfisema de distribución preferente paraseptal. En la región central del LSI ha aparecido un foco de aumento de la densidad en vidrio esmerilado no evidente en estudio previo. Otros focos similares han desaparecido respecto a estudio precedente. No observo infarto pulmonar. Aorta torácica se muestra de calibre normal, con extensas calcificaciones parietales. Hay una sonda enteral con su extremo distal dirigido hacia al abdomen.

Impresión:
Hallazgos compatibles con tromboembolismo pulmonar, que ocupa parcialmente una rama lobar y compromete una rama segmentaria. Signos de hipertensión pulmonar y sobrecarga de ventrículo derecho. Enfermedad pulmonar difusa con caracteres de fibrosis. Foco de vidrio esmerilado de reciente aparición en LSI, puede ser de origen infeccioso.